Hallazgos:
Árbol traqueo-bronquial principal permeable. No observo imágenes de condensación ni nódulos mayores de 5 mm. Superficies pleurales y pericardio sin alteraciones. Corazón de tamaño normal. El tronco de la arteria pulmonar mide 30 mm. Resto de grandes vasos mediastínicos de trayecto y calibre normales. No se observan linfonodos mediastínicos aumentados de tamaño. Esqueleto torácico sin lesiones. Cambios degenerativos de la columna dorsal.

Impresión:
Examen negativo para diseminación de primario conocido.